Tomografía computada de tórax

Descripción de hallazgos:
Árbol traqueobronquial principal permeable. Escasas secreciones traqueales. Extenso patrón micronodular pulmonar de distribución perilinfática conocido, sin cambios significativos. También existen otros numerosos nódulos pulmonares de hasta 10 mm, la mayoría de distribución subpleural, que no han variado significativamente. La lesión masiforme apical derecha, determinada posiblemente por confluencia de micronódulos, ha aumentado levemente de tamaño, mide 18 mm en su eje axial mayor. No se han agregado nuevos nódulos mayores de 6 mm. Enfisema centrolobulillar y paraseptal sustancial, estable. Corazón de tamaño normal. No se observa derrame pericárdico. Grandes vasos mediastínicos de trayecto y calibre normal. Vía venoso central con extremo en vena cava superior. Persisten las adenopatías hiliares y mediastínicas, algunas parcialmente calcificados, que en general mantienen similar tamaño. Leve aumento de tamaño de una adenopatía epipericardíaca derecha, que actualmente mide 9 mm (antes 7 mm). Esqueleto torácico sin lesiones traumáticas ni destructivas. Cambios degenerativos de la columna dorsal y en las articulaciones glenohumerales. Tornillo humeral izquierdo.

Impresión:
Examen comparativo sin identificar signos categóricos de diseminación torácica de primario conocido. Nódulos pulmonares bilaterales de distribución perilinfática estables y aumento de tamaño de la lesión masiforme apical derecha, esto último puede estar en contexto de progresión de la silicosis conocida. Enfisema pulmonar estable Ateromatosis aórtica.